TC DE TÓRAX
HALLAZGOS: Árbol tráqueo-bronquial permeable. No se observan focos de condensación. El nódulo sólido del segmento superior mide 14 mm (media 7 mm). Los pequeños nódulos derechos no presentan cambios. El nódulo en vidrio esmerilado periférico de 7 mm y el de 2 mm en el LII no tienen cambios. Grandes vasos mediastínicos de trayecto y calibre normal. No se observa derrame pleural. Linfonodos mediastinicos sin alteraciones Corazón de tamaño normal.
IMPRESIÓN DIAGNÓSTICA: Aumento de tamaño de nódulo pulmonar en el lóbulo inferior izquierdo